Informe de TC de tórax

Descripción de hallazgos:
Examen técnicamente adecuado, con buena opacificación de la arteria pulmonar y sus ramas. No se observan defectos de llene en el árbol arterial pulmonar compatibles con trombos. Tronco de la arteria pulmonar de 32 mm de diámetro. Cardiomegalia a expensas de aumento de tamaño de cavidades derechas, con relación VD/VI mayor a 1. No se observa derrame pericárdico. Calcificaciones en arterias coronarias. Ha aumentado en forma significativa neumomediastino izquierdo, en la región paracardiaca hacia región cervical inferior. Árbol traqueo bronquial principal permeable. Traqueoceles posterolaterales derechos sin cambios. Disminución de volumen pulmonar bilateral. No se observan focos de condensación. Enfermedad pulmonar difusa caracterizada por opacidades reticulares, opacidades en vidrio esmerilado, bronquiectasias y bronquiolectasias por tracción, con áreas de compromiso peribroncovascular, sin cambios significativos. Nódulos pulmonares calcificados de 10 y 11 mm en el lóbulo inferior izquierdo, de naturaleza benigna. Cambios postquirúrgicos con suturas metálicas en la periferia del lóbulo medio y lóbulo inferior derecho. No se observa derrame pleural. Leve neumotórax izquierdo. Linfonodos mediastínicos aumentados de tamaño, algunos de ellos con calcificaciones, sin cambios significativos.

Impresión diagnóstica:
Examen sin evidencias de tromboembolismo pulmonar. Neumomediastino que ha aumentado significativamente con respecto a examen previo. Leve neumotórax izquierdo. Enfermedad pulmonar difusa, de acuerdo a antecedentes previos, sin cambios significativos. Signos de hipertensión pulmonar. Ateromatosis cálcica de arterias coronarias.